Tomografía computada de tórax
Hallazgos: Vía aérea principal permeable. No se observan focos de condensación. Enfisema centroacinar y paraseptal bilateral. No se observan nódulos pulmonares sospechosos. Tenues opacidades reticulares subpleurales pulmonares bilaterales, de predominio en lóbulos superiores, sugerentes de leve fibrosis, posiblemente en relación con hábito tabáquico. Leve engrosamiento pleural apical bilateral. No se observa derrame pleural. Grandes vasos mediastínicos de calibre conservado. Corazón de tamaño normal. Algunos linfonodos mediastínicos y supraclaviculares bilaterales de hasta 10 mm. Imágenes focales hepáticas hipodensas, posiblemente quistes, la de mayor tamaño de 17 mm.
Impresión: Enfisema pulmonar.